Tomografía computada de tórax

Descripción de hallazgos:
Se obtuvo buena representación del territorio arterial pulmonar median la inyección de medio de contraste endovenoso, el tronco de la arteria pulmonar mide 2 cm, hay adecuada permeabilidad de las ramas intrapulmonares hasta el nivel subsegmentario. Relación de diámetro entre ventrículo derecho y ventrículo izquierdo menor a 1. Árbol traqueo bronquial principal permeable. Compromiso pulmonar difuso caracterizado por múltiples aéreas de relleno alveolar y opacidad en vidrio esmerilado, distribuidas en ambos campos pulmonares predominando en los lóbulos inferiores, las áreas de condensación se distribuyen con patrón perilobulillar. No hay derrame pleural. En el mediastino no se observa adenopatías. Aorta torácica de calibre normal. No hay derrame pleural ni pericárdico.

Impresión:
Examen sin evidencias de tromboembolismo pulmonar. Compromiso pulmonar difuso, con patrón de relleno alveolar a focos múltiples bilateral, el diagnóstico diferencial incluye como primera posibilidad diagnóstica la neumonia organizada (OP) y también a la vasculitis.